Tomografía computada de tórax
Hallazgos: Árbol traqueo-bronquial principal permeable. Extensos focos de condensación bilaterales, de predominio apical, con distribución peribroncovascular y periférica, con respeto subpleural en la región superior derecha y como una gruesa banda en el lado izquierdo. Interna se observa un foco de condensación en el lóbulo inferior derecho. Dilatación bronquial en las zonas de condensación. Se asocian a opacidades parcheadas en vidrio esmerilado, bilaterales, de mayor extensión en el lóbulo medio. Pleura y pericardio sin alteraciones. Corazón de tamaño normal. Grandes vasos mediastínicos de trayecto y calibre normales. No se observan adenopatías mediastínicas. Esqueleto torácico sin lesiones traumáticas ni infiltrativas evidentes. Espondilosis dorsal.
Impresión: Focos de condensación vidrio esmerilado pulmonar bilateral, que plantean el diagnóstico diferencial entre un compromiso infeccioso, neumonia organizada y eventualmente una neumonia eosinófila crónica. Dada la evolución una enfermedad neoplásica parece poco probable.